TC de tórax
Antecedentes clínicos: Derrame pericárdico y pleural. Control. Se compara con tomografía del 27 de octubre de 2020.
Hallazgos: Vía aérea permeable y de calibre conservado. Engrosamiento bronquial bilateral y algunas secreciones en la tráquea. No se observan focos de condensación ni nódulos mayores de 5 mm. Derrame pleural izquierdo leve a moderado con densidad en rango líquido, sin signos de loculación, mayor que en el estudio previo. Atelectasia pasiva pulmonar adyacente. Aorta de trayecto y calibre conservado. Placas de ateroma en la pared aórtica y troncos supraaórticos. Vía venosa en el tronco venoso braquiocefálico izquierdo. Arteria pulmonar de calibre normal. Corazón de tamaño de tamaño normal. Ha disminuido significativamente el derrame pericárdico, persiste el engrosamiento pericárdico. Linfonodos mediastínicos e hiliares levemente aumentados de tamaño, el mayor de ellos subcarinal de 15 mm. Estructura ósea sin lesiones destructivas o infiltrativas. Cambios degenerativos glenohumerales derechos y calcificaciones periarticulares.
Impresión: Disminución del derrame pericárdico. Aumento del derrame pleural izquierdo.